Descripción de hallazgos:
Tubo traqueal a 35mm de la carina. Sonda enteral con extreme en estomago. Árbol tráqueo-bronquial principal permeable. Finas bandas atelectasicas subsegmentarias en el segmento posterior del LSD, con opacidades pulmonares en ambos segmentos posteriores de ambas bases probablemente como fenómenos hiventilatorios.s. No se observan nódulos sospechosos. Grandes vasos mediastínicos de trayecto y calibre normal. Ateromatosis calcica de la aorta toracica y coronaria. No se observa linfonodos mediastínicos aumentados de tamaño. No se observa derrame pleural. Corazón de tamaño normal. No se observa derrame pericardico. Sonda g{astrica avanzada a abdomen.

Impresión:
Finas bandas atelectásicas bilaterales. Ateromatosis calcica de aorta toracica y coronaria.